TC de tórax

Hallazgos:
Árbol tráqueo bronquial principal permeable. Traqueocele póstero lateral derecho sin cambios. No se observa foco de condensación. Pequeños nódulos pulmonares en lóbulos inferiores sin cambios, menores de 3 mm de diámetro. Atelectasia lineal en segmento medial de lóbulo medio sin cambios. No se observa derrame pleural. Superficie pleural y pericárdica sin alteraciones. Grandes vasos mediastínicos sobre trayecto y calibre normal. Aorta ascendente mide 30 mm. Aorta descendente 22 mm y tronco de la arteria pulmonar 24 mm. No se observa linfonodos mediastínicos aumentados de tamaño. Corazón de tamaño normal.

Impresión:
Pequeños nódulos pulmonares de naturaleza indeterminada sin cambios con respecto a examen previo.